Informe de TC de tórax

Hallazgos:
Examen técnicamente adecuado, con buena opacificación de la arteria pulmonar y sus ramas. No se observan defectos de llene en el árbol arterial pulmonar compatibles con trombos. Tronco de la arteria pulmonar de 33 mm de diámetro. Cámaras cardiacas aumentadas de tamaño, con relación VD/VI < 1. Leve derrame pericárdico. Grandes vasos mediastínicos sin alteraciones. La aorta ascendente mide 33 mm. Linfonodos mediastínico prominentes a nivel subaórtico, menores de 10 mm. Árbol traqueo-bronquial principal permeable. Se observan septos interlobulillares finos, de mayor compromiso hacia las bases, asociado a vidrio esmerilado parcheado que se extiende por todo el campo pulmonar, compatibles con congestión pulmonar. Moderado derrame pleural bilateral. Esqueleto torácico sin lesiones.

Impresión diagnóstica:
Examen sin evidencias de tromboembolismo pulmonar. Hallazgos sugerentes de edema pulmonar. Dilatación del tronco de la arteria pulmonar, hallazgo compatible con hipertensión pulmonar Cardiomegalia. Derrame pericárdico de leve cuantía. Derrame pleural bilateral de moderada cuantía.